Informe de TC de tórax

Hallazgos:
Se obtuvo buena representación del tronco y las ramas de la arteria pulmonar. No se observan defectos de llenado sugerentes de trombos en forma bilateral. Calibre del tronco de la arteria pulmonar alcanza 2,5 cm. La relación entre el diámetro del ventrículo derecho y el ventrículo izquierdo es menor a 1. No se observa derrame pericárdico. No se observa derrame pleural. A nivel del parénquima pulmonar no observo focos de condensación, existe fenómenos atelectásicos hipoventilatorios bibasales.

Impresión:
Examen negativo para TEP.